TOMOGRAFÍA COMPUTADA DE TÓRAX
DESCRIPCIÓN DE HALLAZGOS: Árbol traqueo-bronquial principal permeable. Bronquiectasias cilíndricas subsegmentarias bilaterales, de predominio hacia los segmentos basales y lóbulo medio. Opacidades en vidrio esmerilado multifocales, bilaterales, parcialmente confluentes , constituyendo focos de relleno alveolar, de distribución peribroncovascular, de predominio hacia los segmentos basales y del lóbulo medio derecho, asociado a engrosamiento de las paredes bronquiales. No se observan nódulos mayores a 5 mm. No se observa derrame pleural. Corazón aumentado de tamaño. No se observa derrame pericárdico. Grandes vasos mediastínicos de trayecto conservado. Tronco de la arteria pulmonar mide 30 mm en su eje transverso. No se observan linfonodos mediastínicos aumentados de tamaño. Esqueleto torácico sin alteraciones
IMPRESIÓN: Opacidades en vidrio esmerilado y focos de relleno alveolar multifocales, según lo descrito, que podría estar en contexto de cuadro inflamatorio - Infeccioso. Dentro del diagnóstico diferencial esta enfermedad pulmonar intersticial difusa. Bronquiectasias cilíndricas bilaterales. Corazón aumentado de tamaño. Dilatación del tronco de la arteria pulmonar.